Descripción de hallazgos: Tubo endotraqueal a aprox 3.5 cm de la carina Árbol tráqueo-bronquial principal permeable. Grandes vasos mediastínicos de trayecto y calibre normal. Han disminuido las imágenes de condensación y arbol en brote en ambos campos pulmonares, quedando en esas zonas extensas areas de destrucción pulmonar, bronquiectasias y algunas imágenes aereas de paredes finas que pueden corresponder a neumatoceles. Ha aumentado el derrame pleural bilateral No se observa neumotorax En esófago distal se observa área de engrosamiento circunferenciasl de la pared esofágica asociado a dilatacion proximal. Existe líquido en tejidos periesofágico con algunas burbujas de gas, aumento de la densidad de tejidos circundantes y pequeña colección paraesofaghica derecha con nivel hidroaereo. Adenopatias subcarinales y peraorticas con algunas calcificaciones y de leve menor cuantía que en estudio previo. Corazón de tamaño normal. Sonda nasoenteral avanzada a abdomen
Impresión: Regresion parcial de los signos de actividad del cuadro infeccioso pulmonar bilateral. Engrosamiento concentrico en esófago distal con signos compatibles con perforacion. Mediastinitis?? Derrame pleural bilateral moderado, de mayor cuantía que en examen previo.